TC DE TÓRAX
HALLAZGOS: Aorta torácica de calibre conservado en todos sus segmentos. Presenta un diámetro máximo a nivel de la aorta ascendente distal de 30 mm y 18 mm en segmento torácico descendente. Extensas placas ateromatosas calcificadas en el arco aórtico y en segmento descendente. No se identifican imágenes sugerentes de disección, hematomas intramurales ni estenosis significativas. Troncos vasculares supraaórticos de configuración habitual, con calcificaciones en arterias subclavias y vasos carotídeos. Tronco de la arteria pulmonar de calibre normal, mide 20 mm. Corazón de tamaño normal. Normal origen de los vasos coronarios, con calcificaciones. Pericardio fino, sin derrame. No se observa derrame pleural. Vía aérea central principal permeable. Engrosamiento bronquial difuso bilateral leve. Pequeños focos de relleno alveolar, opacidades en vidrio esmerilado y nódulos centrolobulillares que comprometen principalmente el aspecto posterior de los lóbulos superior e inferior derechos. También se identifican escasas opacidades nodulares en los segmentos basales del lóbulo inferior izquierdo. Engrosamientos pleuroparenquimatosas y bronquiectasias apicales bilaterales, de aspecto cicatricial. Bandas parenquimatosas atelectásicas en ambas bases pulmonares. Linfonodos mediastínicos menores de 10 mm. Esqueleto torácico sin lesiones agresivas evidentes. Esófago torácico marcadamente distendido, con contenido y escasas burbujas aéreas, sin identificar por este método engrosamientos parietales significativos.
IMPRESIÓN DIAGNÓSTICA: Pequeños focos de relleno alveolar y opacidades en vidrio esmerilado y nodulares centrolobulillares, de aspecto inflamatorio infeccioso. Ateromatosis aortocoronaria y de vasos supraaórticos. Marcada dilatación del esófago torácico con abundante contenido. Considerar estudio dirigido de acalasia.